HALLAZGOS:
Adecuado contraste de la arteria pulmonar y sus ramas, sin identificarse defectos de llene sugerentes de trombos. Corazón de tamaño conservado, no se observa derrame pericárdico. Extensas calcificaciones en arteria coronaria DA. Calcificaciones de los velos de la válvula aórtica. Aorta de calibre normal, con calcificaciones parietales. No se observaron adenopatías. Tampoco derrame pleural. Vía aérea principal permeable, con engrosamiento difuso las paredes bronquiales. Pequeños focos de relleno alveolar peribroncovasculares en el segmento anterior del lóbulo superior izquierdo y en el segmento basal posterior del lóbulo inferior izquierdo. Pequeñas calcificaciones perihumerales derechas. Secuelas de fracturas costales anteriores derechas.

IMPRESIÓN DIAGNÓSTICA:
Sin evidencias de tromboembolismo pulmonar. Pequeños focos de relleno alveolar pulmonares izquierdos, que puede ser de origen inflamatorio - infeccioso. Ateromatosis aortocoronaria.